TC de tórax
Hallazgos: Examen técnicamente adecuado, con buena opacificación de la arteria pulmonar y sus ramas. A nivel de las arterias basal lateral y posterior del LID se identifica defecto luminar periférico e imagen en tela de araña, hallazgos que pueden corresponder a trombos crónicos. En el resto del árbol arterial no se observan defectos de llene en el árbol arterial pulmonar compatibles con trombos. Tronco de la arteria pulmonar norma, mide 29 mm de diámetro. Cámaras cardiacas de tamaño conservado, con relación VD/VI < 1. Grandes vasos mediastínicos sin alteraciones de relevancia. Calcificaciones parietales aórticas. Escasos linfonodos paratraqueales aumentados de tamaño, de hasta 15mm. Superficies pleurales y pericardio sin alteraciones. Árbol traqueo-bronquial principal permeable. Pulmones adecuadamente insuflados, sin imágenes de condensación ni nódulos. Esqueleto torácico sin lesiones.
Impresión: Examen sin evidencias de tromboembolismo pulmonar actual. A nivel de las arterias para el lóbulo inferior derecho se observan hallazgos que pueden corresponder a un TEP crónico. Ateromatosis cálcica aortica.